TC de tórax
Hallazgos: Árbol traqueo bronquial principal permeable. Atelectasia completa del lóbulo inferior derecho. Atelectasias subsegmentarias en el lóbulo superior derecho y lóbulo medio. Pequeñas imágenes densas en el lóbulo inferior derecho, que pueden corresponder a bronquiolitos. No se observan nódulos sospechosos. Severo derrame pleural derecho, con densidad de líquido y algunos contornos convexos en el lóbulo superior, que pudieran estar dados por algún grado de loculación. Leve derrame pericárdico. Corazón de tamaño normal. Grandes vasos mediastínicos de trayecto y calibre normales. Extensas placas de ateroma calcificadas de aorta, vasos supraaórticos y coronarias. Algunos linfonodos mediastínicos de hasta 10 mm paratraqueales derechos, subcarinales, paracardiacos y paraesofágicos. No se observan lesiones óseas de carácter agresivo. Fracturas costales antiguas derechas.
Impresión diagnóstica: Severo derrame pleural derecho asociado a atelectasia del lóbulo inferior ipsilateral y atelectasia subsegmentarias del lóbulo superior y medio. Leve derrame pericárdico. Extensa ateromatosis aórtica, de vasos supraaórticos y coronaria.